Informe de TC de tórax
Descripción de hallazgos: Vía aérea principal permeable. Tubo traqueal con extremo distal a 20 mm de la carina. Secreciones en el lumen de la tráquea, especialmente en la porción proximal adyacente al tubo. Leve dilatación de la tráquea y los bronquios fuentes. Algunas bronquiectasias cilíndricas en los lóbulos inferiores. La vía aérea presenta calcificación difusa. No se observa focos de estenosis subglótica. Extensos focos de condensación y atelectasia en los lóbulos inferiores, lóbulo medio y segmento lingular, con densidad de tejido adiposo y ocupación bronquial distal. Focos de vidrio esmerilado parcheados en el segmento superior del lóbulo inferior derecho, otros focos similares en el segmento medial del lóbulo medio. Densidades centrolobulillares en vidrio esmerilado peribronquiolares en el segmento apical del lóbulo superior derecho y varios nódulos con distribución centrolobulillar en la língula y lóbulos inferiores, de hasta 4 mm. Enfisema centroacinar destructivo paraseptal sustancial de predominio en los lóbulos inferiores. No se observa derrame pleural. Grandes vasos mediastínicos de calibre normal. Calcificaciones parietales aórticas. Corazón de tamaño normal. Mínima cantidad líquido pericárdico. No se observa adenopatías. Catéter yugular derecho con extremo distal en vena cava superior. Sonda enteral avanzada a estómago. Leve cantidad de líquido libre peritoneal. Atrofia muscular en la cintura escapular y pared torácica, especialmente a derecha. Algunos signos de edema del tejido adiposo subcutáneo de la unión toracoabdominal.
Impresión: Focos de condensación y atelectasia bibasales, que, por sus características son compatibles con neumonía lipoidea. Densidades centrolobulillares bilaterales y focos de vidrio esmerilado del lóbulo inferior derecho y lóbulo medio, que pueden ser de origen inflamatorio. Ateromatosis aórtica. Algunas bronquiectasias bilaterales.